Informe de TC de tórax
Descripción de hallazgos: Vía aérea principal permeable. No se observan focos de condensación. Nódulo de 3 mm. en el lóbulo superior izquierdo (imágen 116) y nódulo subpleural en el segmento basal anterior del lóbulo inferior derecho de 5 mm, inespecíficos. Leve retículo en los segmentos apical y posterior del lóbulo inferior derecho y en el segmento basal anteromedial izquierdo. Superficies pleurales sin alteraciones. Corazón de tamaño normal. Electrodos marcapasos con extremo en VD. Pericardio sin lesiones. Aorta torácica y arteria pulmonar de trayecto y calibre normales. Placas de ateroma, algunas de ellas calcificadas, en aorta, coronarias y troncos supra aórticos. Linfonodos mediastínicos de tamaño normal. Nódulo tiroideo izquierdo menor de 10 mm. Espondilosis dorso-lumbar multisegmentaria con calcificación del ligamento longitudinal anterior.
Impresión: Examen sin hallazgos sugerentes de una enfermedad neoplásica en el tórax. Pequeños nódulos pulmonares inespecíficos. Ateromatosis aorto coronaria.